Tomografía computada de tórax
Hallazgos: Se logra adecuado contraste a nivel de arteria pulmonar y ramas segmentarias. Se observa un gran defecto de llene central compatible con trombo en la arteria pulmonar izquierda con extensión hacia rama lobar inferior y segmentaria para la língula. Bandas atelectásicas basales derechas y leve vidrio esmerilado periférico. Arteria pulmonar a nivel de la bifurcación de calibre normal. Cámaras cardiacas de tamaño normal, sin desviación de septo y con relación VD/VI menor a 1. Grandes vasos mediastínicos de trayecto y calibre normal. Árbol tráqueo-bronquial principal permeable. Opacidades de relleno alveolar parcheadas, periféricas en LII y língula asociadas a vidrio esmerilado. Bandas atelectásicas basales derechas. Nódulo de 3 mm en el segmento lateral de lóbulo medio. Derrame pleural laminar a izquierda. No se observa linfonodos mediastínicos aumentados de tamaño.
Impresión diagnóstica: Tromboembolismo de arteria pulmonar izquierda con extensión lobar inferior y segmentaria hacia la língula sin signos de sobrecarga del ventrículo derecho Focos de condensación y vidrio esmerilado en el lóbulo inferior izquierdo y língula que corresponden a infarto pulmonar y/o hemorragia pulmonar.